Informe de TC de tórax

Hallazgos:
Árbol traqueo-bronquial principal permeable. Parénquima pulmonar con focos de condensación peribroncovascular, perilobulillar y áreas de vidrio esmerilado de distribución parcheada con predominio periférico y en lóbulos inferiores, con signo del atolón, no se observan nódulos. Superficies pleurales y pericardio sin alteraciones. Corazón de tamaño normal. Grandes vasos mediastínicos de trayecto y calibre normales. El tronco de la arteria pulmonar mide 26 mm. No se observan linfonodos mediastínicos aumentados de tamaño. Reservorio de quimioterapia en el hemitórax izquierdo, con catéter venoso con su extremo distal en vena cava superior. Esqueleto torácico sin lesiones óseas destructivas.

Impresión:
Hallazgos compatibles con neumonia organizada que puede estar en contexto de toxicidad a drogas.